Tomografía computada de tórax
Descripción de hallazgos: Adecuado contraste de la arteria pulmonar y sus ramas, sin identificarse defectos de llene sugerentes de trombos. El tronco arteria pulmonar de calibre normal, mide 23 mm. Corazón de tamaño conservado, no se observa derrame pericárdico. Aorta torácica permeable y de calibre normal. No se observa derrame pleural ni adenopatías mediastínicas. Vía aérea principal permeable, traqueostomía bien posicionada. Atelectasia de gran parte del lóbulo inferior izquierdo. No se observa nódulos de morfología sospechosa ni neumotórax. Aumento de volumen y densidad las partes blandas cervicales inferiores, posiblemente en contexto postquirúrgico, con un fino catéter de drenaje en su espesor. No se observa colecciones líquidas. No se observa lesiones óseas de carácter agresivo.
Impresión: Sin evidencia de tromboembolismo pulmonar. Atelectasia del lóbulo inferior izquierdo.